Hallazgos: Árbol tráqueo-bronquial principal permeable. Grandes vasos mediastínicos de trayecto y calibre normal. Ateromatosis calcica de la aorta torácica y válvula aortica. Pulmones bien insuflados, sin imágenes de condensación, Nódulo calcificado de 4mm en el segmento apical del LSD. Nódulo de 6mm en el segmento basal medial del LID. No se observa derrame pleural. No se observa linfonodos mediastínicos aumentados de tamaño. Corazón de tamaño normal. Calcificaciones en arterias coronarias. Disminución de la densidad tomografica normal de la aorta.
Impresión: Nódulo pulmonar calcificado de aspecto benigno. Nódulo sólidos de naturaleza indeterminada. Aterosclerosis de la aorta torácica .